Tomografía computada de tórax

Hallazgos:
Árbol tráqueo bronquial principal permeable. No se observan imágenes de condensación. Nódulo sólido de 10 mm en el segmento posterior del lóbulo superior derecho, con pequeña calcificacion puntiforme excentrica y asociado a banda parenquimatosa (Imagen 153). Opacidad nodular de 7 mm en el segmento lingular superior (Imagen 228). Enfisema centrolobulillar. Pequeñas atelectasias subsegmentarias basales. No se observa derrame pleural ni neumotórax. Superficies pleurales y pericardio sin alteraciones. Corazón de tamaño normal. Aorta y tronco de la arteria pulmonar de trayecto y calibre normales. Placas de ateroma hipodensas algunas parcialmente calcificadas en la aorta. No se observa linfonodos mediastínicos aumentados de tamaño. Espondilosis de la columna dorsal. No se observan lesiones traumáticas ni destructivas en el esqueleto torácico. Esófago distendido, con líquido en su interior.

Impresión:
Nódulo pulmonar derecho de aspecto indeterminado. Se sugiere controlar. Enfisema pulmonar. Ateromatosis aórtica.